Hallazgos: Árbol traqueo-bronquial principal permeable. Pulmones adecuadamente insuflados, sin imágenes de condensación ni nódulos. Densidades en vidrio esmerilado y reticulares de distribucion peribroncovascular en ambos lóbulos inferiores, lo que determina respeto subpleural. Se asocia a escasas bronquiolectasias por traccion . El compromiso es menor a un 20%. Imagen quística de 8 mm en el lóbulo medio, con contenido aereo. Escasas imagenes de fibrosis periosteofitos en el segmento basal medial del LID. Corazón de tamaño normal. Pericardio sin alteraciones. Grandes vasos mediastínicos de trayecto y calibre normales. Ateromatosis de la aorta y arteria braquiocefálica. El tronco de la arteria pulmonar es de calibre normal, mide 24 mm. No se observan linfonodos mediastínicos aumentados de tamaño. Leve dilatación del esofago. Esqueleto torácico sin lesiones de carácter agresivo.
Impresión: Enfermedad intersticial de escasa profusión y con escasos elementos de fibrosis. Por la distribución peribroncovascular y el respeto subpleural cabe plantear la posibilidad de NSIP. Ateromatosis aortica leve.